Hallazgos:
Árbol traqueo-bronquial principal permeable. Extensas imágenes de condensación - atelectasias y vidrio esmerilado que comprometen la mayor parte del lóbulo inferior izquierdo, principalmente en los segmentos basales y parte del lóbulo superior izquierdo en el segmento ápico posterior. Atelectasias subsegmentarias basales derechas. Difuso engrosamiento pleural izquierdo irregular, parcheado, asociado a leve derrame pleural loculado. Leve derrame pleural derecho. Corazón de tamaño normal. Moderado derrame pericárdico. Grandes vasos mediastínicos de trayecto y calibre normales. Adenopatías mediastínicas e hiliares bilaterales, la de mayor tamaño, hiliar derecha de hasta 14 mm. Adenopatías axilares derechas de hasta 15 mm. Lesiones nodulares en la mama izquierda que realzan tras el uso de contraste, con tendencia a confluir, ubicadas en los cuadrantes internos. Masa de partes blandas de contornos mal definidos, centrada en la pared torácica izquierda anterior, que hacia anterolateral infiltra los músculos pectorales, esternón y los arcos costales anteriores izquierdos, hacia posteromedial se extiende hacia el mediastino anterior infiltrando la pared del VI y parte del VD. Hacia posterolateral se extiende a través de engrosamiento pleural difuso parcheado, descrito previamente. Pequeña masa de partes blandas que determina lesión lítica en el aspecto posterior del quinto cuerpo vertebral dorsal. En los segmentos abdominales visibles se identifican numerosas lesiones focales hepáticas hipodensas, sugerentes de metástasis de primario conocido, la de mayor tamaño mide 34 mm en el segmento VIII. Leve ascitis suprahepática.

Impresión:
Cáncer de mama izquierdo con extensa infiltración local de la pared torácica anterior izquierda, mediastino anterior, pericardio y ventrículos, asociado a metástasis ganglionares axilares derechas, óseas, pleural izquierda y hepáticas. Condensación - Atelectasia asociado a vidrio esmerilado en ambos lóbulos izquierdos, de predominio en el inferior. Leve derrame pleural derecho asociado a atelectasias subsegmentarias basales pasivas.